Descripción de hallazgos:
Cambios Post quirúrgicos y elementos de sutura en el lóbulo inferior izquierdo. No se observan focos de condensación ni nódulos pulmonares. Leve engrosamiento pleural basal izquierdo. Enfisema pulmonar de predominio centro lobulillar, mayor en los lóbulos superiores. Grandes vasos de trayecto y calibre conservado. Placas de ateroma calcificadas en la pared aórtica. Corazón de tamaño normal. Pericardio sin alteraciones. Linfonodos hiliares y mediastínicos normales. No se identifican lesiones óseas.

Impresión:
Examen sin hallazgos sugerentes de recidiva o diseminación secundaria de su enfermedad de base. Enfisema pulmonar.